Hallazgos: Vía aérea principal permeable. Leve engrosamiento parietal bronquial. No se identifica imágenes de condensación ni nódulos sospechosos No se identifica derrame pleural ni neumotórax. Corazón de tamaño normal. No se identifica derrame pericárdico. Arterias coronarias de configuración habitual con extensas calcificaciones en arteria coronaria derecha, tronco izquierdo, descendente anterior, circunfleja y primera marginal. Tronco de arteria pulmonar dilatado, de 32 mm. No se observa calcificaciones de la aorta ascendente tubular. No se observan adenopatías mediastínicas. No se identifica lesiones óseas traumáticas ni destructivas. La distancia mínima entre la tabla interna del esternón y el pericardio es de 4 mm. Aumento de volumen e imagen nodular hipodensa renal izquierda, parcialmente caracterizable. Disminución de densidad difusa del hígado compatible con esteatosis.
Impresión: Extensas calcificaciones de arterias coronarias. Dilatación del tronco de la arteria pulmonar. Nódulo renal izquierdo de naturaleza indeterminada.